Tomografía computada de tórax
Hallazgos: Se obtiene contraste adecuado de la arteria pulmonar y sus ramas. No se observa defecto de llene sugerente de trombo. Tronco de la arteria pulmonar de calibre normal. Cámaras cardíacas de tamaño normal. Relación VD/VI menor a 1. Árbol tráqueo-bronquial principal permeable. Aorta de trayecto y calibre normal. Bandas atelectásicas en ambos lobulos inferiores. También se observa imágenes de relleno alveolar con patrón perilobulillar, lo que se describe en neumonia organizada (COP). No se observa derrame pleural. No se observa linfonodos mediastínicos aumentados de tamaño. Corazón de tamaño normal. Discreto engrosamiento pericardico.
Impresión: Examen negativo para tromboembolismo pulmonar.. Bandas atelectasicas bibasales y densidades con patrón perilobulillar ¿neumonia criptogenica organizada?